Tomografía computada de tórax

Descripción de hallazgos:
Vía aérea principal permeable. No se observa focos de condensación. Opacidades reticulares y lineales, con leve engrosamiento septal en la periferia del lóbulo medio, língula y lóbulos inferiores, con discreto respeto subpleural, que persisten en adquisición en prono. No se observa panalización. Nódulo sólido del segmento anterior del lóbulo superior derecho de 4 mm (imagen 130). No se observa nódulos pulmonares sospechosos. Nódulos de morfología poligonal cisurales izquierdos, compatibles con linfonodos intrapulmonares. No se identifica derrame pleural. Grandes vasos mediastínicos permeables y de calibre normal. Corazón de tamaño normal. No se observa derrame pericárdico. Linfonodos mediastínicos de tamaño normal. Nódulos tiroideos derechos, el mayor de 12 mm. Esqueleto torácico sin lesiones infiltrativas, traumáticas.

Impresión:
Signos de enfermedad pulmonar intersticial leve. Nódulos tiroideos derechos.